Tomografía computada de tórax
Antecedentes clínicos: Fibrosis pulmonar. No se dispone de estudios previos para comparar.
Descripción de hallazgos: Vía aérea permeable. Enfermedad pulmonar intersticial caracterizada por retículo, aumento atenuación en vidrio esmerilado bilateral de distribución parcheada, con compromiso peribroncovascular y periférico, asociado a algunas bronquiectasias por tracción. No se observa panal. Las alteraciones tienen un leve predominio en el tercio medio. Algunas zonas de menor atenuación escasas, que pueden corresponder a atrapamiento aéreo. Respeto relativo de los senos costofrénicos posteriores. No se observan focos de condensación o nódulos mayores de 5 mm. Pleura normal. Aorta y arteria pulmonar de calibre conservado. Corazón de tamaño normal. Linfonodos mediastínicos de tamaño normal. Estructura ósea sin lesiones destructivas o infiltrativas.
Impresión: Enfermedad pulmonar intersticial atípica para UIP, con hallazgos que sugieren una neumonitis por hipersensibilidad crónica.